TOMOGRAFÍA COMPUTADA DE TÓRAX

HALLAZGOS:
Árbol traqueo-bronquial principal permeable. No se observa imágenes de condensación. Los dos pequeños nódulos sólidos del segmento basal posterior del LII (imagen 207 y 231) de 3 mm, se mantienen estables. No han aparecido nuevos nódulos. No se observa derrame pleural ni pericárdico. Corazón de tamaño normal. Grandes vasos mediastínicos de trayecto y calibre normales. Fina placa de ateroma calcificadas en el arco aórtico. No se observan adenopatías mediastínicas o hiliares. Reservorio de quimioterapia en el espesor del tejido celular subcutáneo de la región pectoral izquierda, con extremo distal del catéter en vena cava superior. Tenue esclerosis en el manubrio esternal, de aspecto no agresivo, sin cambios. No se observan lesiones osteolíticas. Espondilosis dorsal.

IMPRESIÓN DIAGNÓSTICA:
Estabilidad de los pequeños nódulos del LII. Ateromatosis aórtica.